TOMOGRAFÍA COMPUTADA DE TÓRAX

DESCRIPCIÓN DE HALLAZGOS:
Examen limitado por artefacto de movimiento. Adecuada opacificación de las arterias pulmonares hasta sus ramas secundarias. No se observan defectos endoluminales compatibles con trombos. El tronco de la arteria pulmonar se observa aumentado de calibre, mide hasta 3,8 cms de diámetro. Aumento de tamaño de las cavidades cardiacas. Relación ventr Der/ ventr Izq menor a uno. No se observa derrame pericárdico. Reflujo de medio de contraste a vena cava inferior. Aorta de calibre y trayecto normal Campos pulmonares adecuadamente insuflados. Moderado derrame pleural a derecha y leve a izquierda asociado a condensación pasiva de ambos lóbulos inferiores Pequeñas imágenes hipodensas a nivel del parénquima pulmonar, de predominio de ambos vértices y de distribución centrilobulillar compatible con enfisema. Aumento difuso de la densidad del parénquima pulmonar en vidrio esmerilado asociado a algunos septos engrosados que puede estar en el contexto de congestión pulmonar. No se observan adenopatías hiliares. Adenopatía mediastínica, pre aórtica de 13 mm.

IMPRESIÓN:
Examen negativo para TEP. Aumento de tamaño de cavidades cardiacas asociado a signos de hipertensión pulmonar. Hallazgos compatibles con congestión pulmonar. Enfisema centrilobulillar. Moderado derrame pleural derecho. /addendum 3/10/2011 Addendum escrito por: Addendum: En revision posterior se idnetifica dilatación del segmetno inicial de la aorta ascendente de hasata 58 mm de diametro. Se comunica con paciente para estudio con su medico tratante